Hallazgos:
Árbol traqueo bronquial proximal permeable. No se identifica focos de condensación, derrame pleural ni neumotórax. Opacidades nodulares periféricas de en vidrio esmerilado de aproximadamente 15 mm en el lóbulo superior derecho (imagen 143). Grandes vasos mediastínicos de calibre y trayecto normales. Corazón tamaño normal, no se observa derrame pericárdico. No se identifican adenopatías mediastínicas. Algunos linfonodos hiliares izquierdos calcificados. Nódulo tiroideo parcialmente calcificado en el lóbulo izquierdo, mide 26 x 31 mm. No se identifica lesiones óseas traumáticas ni destructivas torácicas. En ventana ósea no se observa lesiones traumáticas o infiltrativas.

Impresión diagnóstica:
Pequeñas opacidades en vidrio esmerilado nodulares en el lóbulo superior derecho, inespecíficas. Nódulo tiroideo izquierdo.